Hallazgos:
Extenso compromiso pulmonar bilateral caracterizado predominantemente por panal y retículo intralobulillar con bronquiectasias y bronquiolectasias por tracción. No ha variado significativamente con respecto a examen previo del 20/07/17. El tronco de la arteria pulmonar se observa de calibre dentro de rangos normales (30 mm). La relación aorta ascendente/ arteria pulmonar es menor a 1. Corazón de tamaño dentro de rangos normales. No se observa derrame pericárdico. Linfonodos mediastínicos aumentados de tamaño, sin cambios. Calcificaciones en territorio de coronarias.

Impresión:
Enfermedad pulmonar difusa fibrosante con patrón compatible con UIP, estable con respecto a examen previo.